Descripción de hallazgos:
Árbol tráqueo-bronquial principal permeable. Grandes vasos mediastínicos de trayecto y calibre normal. Linea venosa en vena braquiocefálica izquierda. Pulmones bien insuflados,. Presenta extensas areas de vidrio esmerilado bilateral de predominio de segmentos superiores, asociadas a condensaciones peribroncovasculares basales bilaterales y de segmentos apical derecho y ápicoposterior izquierdo. No se observa neumotórax ni neumomediastino. No se observa linfonodos mediastínicos aumentados de tamaño. Corazón de tamaño normal.

Impresión diagnóstica:
Extenso de vidrio esmerilado bilateral con condensaciones, compatible con infección de microorganismos oportnistas. Derrame pleural derecho.